TC de tórax

Hallazgos:
Examen técnicamente adecuado, con buena opacificación de la arteria pulmonar y sus ramas. En este control no se identifica defectos de llene en el árbol arterial pulmonar previamente descritos en estudio de 15/08/2017, así como tampoco nuevas imágenes que sugieran trombos. Tronco de la arteria pulmonar de 24 mm de diámetro. Cámaras cardiacas de tamaño conservado, con relación VD/VI < 1. Aorta torácica de trayecto y calibre conservado. No se observan linfonodos mediastínicos aumentados de tamaño. Superficies pleurales y pericardio sin alteraciones. Árbol traqueo-bronquial principal permeable. Pulmones adecuadamente insuflados, sin imágenes de condensación ni nódulos sospechosos. Tenues opacidades lineales en los segmentos basales posteriores de ambos lóbulos inferiores, posiblemente por hipoventilación. Atelectasias subsegmentarias bibasales. Esqueleto torácico sin lesiones traumáticas ni infiltrativas evidentes.

Impresión diagnóstica:
Examen sin evidencias de nuevo tromboembolismo pulmonar y con repermeabilización de los vasos previamente afectados. Atelectasias subsegmentarias bibasales.